DESCRIPCIÓN DE HALLAZGOS:
Se obtuvo buena representación del territorio arterial pulmonar mediante la inyección de medio de contraste, si bien hubo artefactos de movimiento respiratorio que limitan la evaluación. No se observan defectos de llene hasta el nivel segmentario. El tronco de la arteria pulmonar es de calibre normal. Existe hemotórax derecho moderado caracterizado por contenido hiperdenso en la cavidad pleural, existiendo un par de estructuras vasculares serpinginosas con intenso realce en el parénquima pulmonar adyacente. Tubo de drenaje pleural ingresando por anterior y con su extremo distal dirigido al tercio medio del hemitórax derecho. Leve neumotórax derecho residual. Derrame pleural izquierdo sin características de componente hemático. Extenso neumomediastino distribuido fundamentalmente en las regiones paratraqueal superior e inferior. La tráquea presenta un tubo en su interior, tiene su extremo distal a 4 cm de la carina, llama la atención imagen de discontinuidad de la pared de la vía aérea en el origen del bronquio fuente izquierdo que puede corresponder a una lesion de la vía aérea a este nivel. La aorta torácica es de calibre normal, no observo alteraciones de su contorno. Discreto aumento de la densidad del tejido adiposo mediastínico por contenido líquido en el área retroesternal alta sin conformar un hematoma propiamente tal, hallazgo asociado a algunas burbujas de gas a este nivel. Corazón con aumento de tamaño del ventrículo derecho. No observo derrame pericárdico. Vías venosas centrales, una por vía subclavia y otra por vía yugular interna a derecha, ambas con extremo distal a nivel de la vena cava superior. Condensación con disminución de volumen, del lóbulo inferior derecho. Extenso enfisema de partes blandas de la pared torácica y del cuello.

IMPRESIÓN:
Imagen sugerente de lesión de vía aérea a nivel del origen del bronquio fuente izquierdo. Extenso neumomediastino, leve neumotórax derecho y extenso enfisema subcutáneo de la pared torácica y el cuello. Hemotórax derecho.